Hallazgos: El nódulo descrito en el segmento anterior del lóbulo superior izquierdo no ha variado significativamente de tamaño, si bien en el presente control impresiona calcificado (imagen 53). El nódulo paracisural triangular a derecha no hay variado su tamaño, mide aproximadamente 4 mm (imagen 70). No se observa otros nódulos sospechosos. Opacidad lineal subpleural en el segmento lingular inferior. No observo adenopatías mediastínicas. Corazón y grandes vasos de calibre y trayecto normales. No observo lesiones óseas sospechosas.
Impresión diagnóstica: Pequeños nódulos pulmonares de naturaleza indeterminada, los que han permanecido estables desde diciembre 2013.